Informe de TC de tórax

Descripción de hallazgos:
Vía aérea principal permeable. No se observan imágenes de condensación ni nódulos pulmonares mayores de 3 mm. Superficies pleurales y pericardio sin alteraciones. Grandes vasos mediastínicos de calibre conservado y permeables. Corazón de tamaño normal. No se identifican linfonodos mediastínicos aumentado de tamaño. No se observan lesiones óseas destructivas ni traumáticas en el esqueleto torácico. Disminución difusa de la densidad ósea. Secuela consolidada de fractura en quinto arco costal anterior izquierdo. Irregularidad e interrupción cortical en relación a la novena unión costocondral derecha, con pequeño fragmento óseo adyacente. Hernia hiatal por deslizamiento y leve dilatación del esófago medio. Nódulos tiroideos derechos, con uno de mayor tamaño de 16 mm.

Impresión diagnóstica:
Estudio sin evidencia de compromiso neoplásico en tórax. Nódulos tiroideos derechos. Hernia hiatal. Secuela consolidada de fractura del quinto arco costal izquierdo e imagen sugerente de fractura reciente del 9º arco costal anterior derecho